Hallazgos:
Vía aérea principal permeable. Extenso compromiso pulmonar bilateral caracterizado por vidrio esmerilado difuso y pequeños focos de condensación periféricos en el segmento posterior del lóbulo superior derecho y en porciones más altas de los lóbulos inferiores. No se observa neumotórax ni derrame pleural. Grandes vasos mediastínicos de calibre normal. Corazón de tamaño normal, no se observa derrame pericárdico. Sin lesiones óseas de carácter agresivo. Pequeña adenopatía paratraqueal inferior derecha de 11 mm. Disminución difusa de la densidad hepática.

Impresión:
Hallazgos pulmonares altamente sugerente de neumonía por Covid 19. Pequeña adenopatía paratraqueal derecha. Esteatosis hepática difusa.